Tomografía computada de tórax

Hallazgos:
Tráquea y bronquios principales permeables. En el parénquima pulmonar se observan bandas atelectásicas en ambas bases y condensación atelectásica en parte del lóbulo inferior derecho especialmente en los segmentos medial y posterior, en correspondencia con escoliosis severa con desviación de la columna hacia este mismo lado. No se observan septos engrosados ni engrosamiento de paredes bronquiales que sugieran congestión vascular. Corazón de tamaño normal. Dilatación del tronco de la arteria pulmonar la que mide hasta 3.3 cm y sugiere una hipertensión pulmonar. Ateromatosis aórtica. No se observa derrame pericárdico. En el territorio vascular pulmonar no se observan defectos de llene que sugieran tromboembolismo. No hay dilatación de arterias bronquiales ni patrón en mosaico en el parénquima.

Impresión:
Hallazgos sugerentes de hipertensión pulmonar. Ateromatosis aórtica. Opacidades atelectásicas bilaterales, mayor en el lóbulo inferior derecho. Escoliosis severa.